TC de tórax

Hallazgos:
Tubo de drenaje pleural izquierdo con extremo distal en espacio pleural apical. Neumotórax izquierdo laminar. Enfisema paraseptal y centrolobulillar comprometiendo fundamentalmente lóbulos superiores y segmentos superiores de los lóbulos inferiores, con grandes bulas, en mayor numero a derecha. Escaso neumomediastino. Árbol tráqueo-bronquial principal permeable, de calibre normal. Grandes vasos mediastínicos de trayecto y calibre normales. No se observa derrame pleural. No se observa linfonodos mediastínicos aumentados de tamaño. Corazón de tamaño normal.

Impresión:
Neumotórax izquierdo, con tubo de drenaje bien posicionado. Enfisema pulmonar. Neumomediastino.